Tomografía computada de tórax

Hallazgos:
Examen limitado por adquisición en espiración y artefacto de movimiento respiratorio y cardíaco, el examen se realizó sin gatillado electrocardiográfico, debido a las condiciones hemodinámicas del paciente. Aorta torácica permeable y de calibre normal. No se observa flap de disección, hematoma intramural ni cambios inflamatorios perivasculares. Algunas placas de ateroma calcificadas parietales en el arco y aorta descendente abdominal. El origen de los troncos supraaórticos, tronco celíaco y arteria mesentérica superior permeables. Corazón de tamaño conservado. Calcificaciones en el trayecto de las arterias coronarias. Tronco arteria pulmonar de calibre normal, permeable, así como las ramas principales. No se observa derrame pleural ni pericárdico, tampoco neumotórax. No se identifican adenopatías. Muy pequeña hernia hiatal por deslizamiento. Vía aérea principal permeable. No se observa focos de condensación ni nódulos pulmonares de carácter sospechoso. Opacidades en vidrio esmerilado en las zonas dependientes de ambos pulmones, de aspecto hipoventilatorio. Esófago proximal dilatado, con contenido líquido y gas. Sin lesiones óseas de carácter agresivo. Nódulos hipodensos renales, de aspecto quístico, el mayor a izquierda de 59 mm.

Impresión:
Sin evidencias de síndrome aórtico agudo. Ateromatosis aortocoronaria.